TC de tórax

Hallazgos:
Árbol traqueo bronquial principal permeable. No se observa nódulos pulmonares. No se observa linfonodos mediastínicos aumentados de tamaño. Cámaras cardíacas de tamaño normal. Grandes vasos mediastinicos sin alteraciones, No se observa derrame pleural